Informe de TC de tórax

Hallazgos:
Tráquea y bronquios principales permeables. No se observa focos de condensación pulmonar. Nódulos pulmonares bilaterales de distribución al azar, el de mayor tamaño mide 12 mm subpleura en el segmento basal posterior del lóbulo inferior derecho (imagen 208). No se observa derrame pleural. Corazón de tamaño normal. Pericardio fino. Ateromatosis aórtica hipodensa. Grandes vasos mediastínicos de trayecto y calibre normales. Dilatación y defecto de llene central hipodenso en la rama de la arteria pulmonar para el segmento basal posterior del lóbulo inferior derecho. Linfonodos mediastínicos e hiliares de tamaño normal. Engrosamiento parietal asimétrico del esófago distal, con compromiso del cardias, que determina una obstrucción casi completa del lumen y dilatación proximal, alcanza un espesor máximo aproximado de 31 mm y una longitud aproximada en el eje craneocaudal de 11 cm. No se identifica lesiones óseas de aspecto agresivo. Signos de tiroidectomía parcial derecha.

Impresión:
Engrosamiento parietal de aspecto neoplásico de esófago distal y unión gastroesofágica. Nódulos pulmonares bilaterales, de aspecto metastásico. Tromboembolismo pulmonar de aspecto reciente segmentario basal posterior derecho, sin signos de sobrecarga ventricular derecha. Ateromatosis aórtica.